TC de tórax

Hallazgos:
Vía aérea principal permeable. Algunas impactaciones mucosas en la vía aérea distal. Opacidades centrolobulillares pequeñas en vidrio esmerilado en segmento posterior de lóbulo superior derecho. Escasas bronquiolectasias por tracción y panalización en la periferia de los segmentos basales del lóbulo inferior derecho, hallazgos similares en menor cuantía basales izquierdos. Nódulo sólido bien delimitado de 5 mm en segmento anterior de lóbulo superior derecho, parcialmente visible en estudio de 2014. Enfisema centrolobulillar leve. Bandas pleuroparenquimatosas apicales. Superficies pleurales y pericardio sin alteraciones. Grandes vasos mediastínicos de calibre conservado. Ateromatosis aórtica, de troncos supraaórticos y coronaria. Corazón de tamaño normal. No se observan linfonodos mayores de 10 mm en el mediastino. No se observan lesiones óseas destructivas en el esqueleto torácico.

Impresión diagnóstica:
Áreas de fibrosis pulmonar bibasales, mayor en lóbulo inferior derecho, inespecíficas.. Pequeño foco de bronquiolitis en el lóbulo superior derecho. Enfisema pulmonar. Ateromatosis aórtica y coronaria.